Tomografía computada de tórax

Hallazgos:
Árbol traqueo bronquial principal permeable. Atelectasia subsegmentarias bibasales. No se observan focos de condensación ni nódulos sospechosos. Superficies pleurales y pericardio sin alteraciones. Vasos mediastínicos de calibre y trayecto normal. Minima placa de ateroma calcificada en aorta ascendente a nivel de la unión sinotubular. Ateromatosis cálcica del arco aórtico y severa ateromatosis coronaria. No se observan linfonodos mediastínicos mayores de 10 mm. Esqueleto torácico sin lesiones óseas traumáticas ni sustitutivas.

Impresión:
Ateromatosis aórtica leve y extensa ateromatosis coronaria.